TC de tórax
Hallazgos: Árbol traqueo-bronquial principal permeable. Atenuación en mosaico difuso, con menor calibre de los vasos en las áreas de menor atenuación, que no aumenta en espiración, sugerente de mosaico de perfusión. No se observan imágenes de condensación. No se observa derrame pleural. Calcificaciones pleurales derechas, inespecíficas. Superficies pleurales y pericardio sin alteraciones. Corazón de tamaño normal. Calcificaciones coronarias. Aumento de calibre de la aorta ascendente hasta 44 mm. Ateromatosis cálcica aórtica y de vasos supra aórticos. Aumento de diámetro del tronco de la arteria pulmonar hasta 32 mm. No se observan linfonodos mediastínicos aumentados de tamaño. Esqueleto torácico sin lesiones traumáticas ni infiltrativas evidentes.
Impresión: Aumento de diámetro del tronco de la arteria pulmonar y tenue mosaico de perfusión, lo que puede estar en el contexto de hipertensión pulmonar crónica. Dilatación aneurismática de la aorta ascendente. Ateromatosis aorto-coronaria y de vasos supra aórticos.